Informe de TC de tórax

Antecedentes:
Sospecha de vasculitis de Wegener, ANCA p positivo. Se compara con examen de 2016.

Hallazgos:
Vía aérea principal permeable. La pared de la tráquea de grosor normal. Compromiso pulmonar bilateral, significativamente mayor a derecha, caracterizado por áreas de relleno alveolar y vidrio esmerilado, en algunas zonas con distribución perilobulillar, con leve dilatación bronquial, en el pulmón izquierdo el compromiso es fundamentalmente vidrio esmerilado, con algunos pequeños focos de relleno alveolar periféricos peribroncovasculares en la língula y lóbulo inferior. Nódulo pulmonar sólido apicoposterior izquierdo de 7 mm, sin cambios. No se observa derrame pleural ni pericárdico. Grandes vasos mediastínicos permeables. Dilatación del tronco arterial pulmonar, mide 35 mm. Placas de ateroma parcialmente calcificadas parietales aórticas. Aumento difuso de tamaño de la glándula tiroides. Corazón con leve aumento tamaño a expensas de la aurícula izquierda. Linfonodos aumentados de tamaño en mediastino en los grupos paratraqueales inferiores, subcarinales, subaórticos e hiliares bilaterales de hasta 14 mm Catéter central yugular derecho con extremo distal en aurícula Sin lesiones óseas de carácter agresivo. Calcificaciones parietales de la vesícula biliar y un cálculo en el lumen del fondo vesicular.

Impresión:
Compromiso alveolar multifocal asimétrico de predominio a derecha que, dados los antecedentes, puede corresponder a hemorragia alveolar. Dilatación de la arteria pulmonar. Adenopatías hiliares y mediastínicas. Bocio difuso. Ateromatosis aórtica.